Hallazgos: Árbol traqueo-bronquial principal permeable. Leve engrosamiento bronquial difuso. Pulmones con opacidades parcheadas en vidrio esmerilado, bilaterales de predominio periférico. Asociada bronquiectasias y pequeños quistes pulmonares. Que impresiona comprometer menos del 50% del parénquima pulmonar. Persisten los múltiples nódulos centrolobulillares en vidrio esmerilado, de predominio en lóbulos superiores, sin cambios. Atelectasias lineales en ambas bases pulmonares No se identifica derrame pleural. Pericardio sin alteraciones. Corazón de tamaño normal. Grandes vasos mediastínicos de trayecto y calibre normales. Tronco arteria pulmonar de 23 mm de diámetro. Leve ateromatosis calcificada aórtica. Linfonodos mediastínicos de tamaño normal. Esqueleto torácico sin lesiones.
Impresión diagnóstica: Neumonía multifocal con hallazgos altamente sugerentes de neumopatía por CoVID 19. Nódulos centrolobulillares en vidrio esmerilado sugerentes de bronquiolitis respiratoria asociada a tabaco, sin cambios. Leve ateromatosis calcificada aórtica.